INFORME DE TC DE TÓRAX
DESCRIPCIÓN DE HALLAZGOS: Examen limitado por artefacto de movimiento respiratorio. Árbol traqueobronquial principal permeable. Extenso vidrio esmerilado bilateral difuso, de distribución predominantemente peribroncovascular, asociado a engrosamiento septal, constituyendo un patrón en "empedrado", que se acompaña de focos de condensación peribroncovasculares en los lóbulos inferiores. El parénquima pulmonar no comprometido corresponde a menos de 25%. Enfisema centroacinar leve y paraseptal substancial. No se observa derrame pleural. Corazón de tamaño conservado. Ateromatosis coronaria. No se observa derrame pericárdico. Grandes vasos mediastínicos de calibre normal. Ateromatosis aórtica y supraórtica. No se observa adenopatías. Compromiso óseo difuso mixto, con lesiones líticas y blásticas, destacando múltiples fracturas costales bilaterales, en distinto todo tiempo de evolución, acuñamientos vertebrales dorsales medios y una gran lesión osteolítica con componente de partes blandas en la escápula derecha. Calcificaciones esplénicas.
IMPRESIÓN: Neumonía multifocal extensa, con patrón indeterminado para COVID-19, por lo que se debe incluir éste y otros diagnósticos diferenciales. Compromiso óseo difuso, según lo descrito, de aspecto metastásico. Enfisema pulmonar. Ateromatosis aortocoronaria y supraórtica.